Hallazgos:
Árbol traqueo bronquial principal permeable. Pulmones adecuadamente insuflados, sin imágenes de condensación . Nódulo cisural izquierdo con aspecto de linfonodo (imagen 132). Corazón de tamaño normal. Grandes vasos mediastínicos de trayecto y calibre normales. No se observan linfonodos mediastínicos aumentado de tamaño. Nódulos tiroideos bilaterales, el mayor de 10 mm en el lobulo derecho. . Abundante remanenete de tejido timico en mediastino anterior.

Impresión:
Bocio multinodular. Remanente tímico en mediastino anterior ¿hiperplasia tímica?